Hallazgos:
Arbol traqueobronquial principal permeable. No se observa linfonodos mediastinicos aumentados de tamaño. Patrón micronodular en ambos pulmones, comprometiendo fundamentalmente los lóbulos superiores. Nódulo de 7 mm de diámetro en el segmento anterior del lóbulo superior derecho. Nódulo de 8 mm de diámetro en el segmento lateral del lóbulo medio. Nódulo de 3 mm de diámetro paracisural en el segmento superior del lóbulo inferior derecho. Nódulo de 6 mm de diámetro en el segmento basal posterior del lóbulo inferior izquierdo. Nódulo de 6 mm de diámetro en el segmento basal anterior del lóbulo inferior izquierdo. Nódulo de 5 mm de diámetro paracisural en el segmento superior del lóbulo inferior izquierdo. Dilatación fusiforme de la aorta descendente proximal, alcanzando un diámetro de aproximadamente 3,9 cm.

Impresión diagnóstica:
Patrón micronodular compatible con neumoconiosis. Dilatación fusiforme de la aorta descendente proximal, posiblemente variante anatómica. Nódulos pulmonares de naturaleza indeterminada.